INFORME DE TC DE TÓRAX
HALLAZGOS: Tubo traqueal insinuado en bronquio derecho, bronquios principales permeables. Parénquimas pulmonares presentan alteración de la arquitectura caracterizado por opacidad reticular de distribución periférica, pequeños quistes , y bronquiectasias por tracción, sin panal. No observo foco de consolidación. Mínimo derrame pleural bilateral, atelectasia pasiva basal posterior bilateral. Corazón y vasos mediastino de calibre y trayecto normal. Numerosos linfonodos en la región supra aórtica, que no cumplen criterio de tamaño para considerar adenopatías. Vía venosa yugular bilateral, izquierda con extremo en el tronco izquierdo, y la derecha a nivel de la vena cava superior. Sonda enteral por esófago torácico con extremo distal a nivel gástrico.
IMPRESIÓN DIAGNÓSTICA: Alteración pulmonar difusa con elementos de fibrosis y patrón de posible UIP. Leve derrame pleural bilateral con atelectasia pasiva basal posterior asociada. Ateroma de la aorta torácica.